Hallazgos: Vía aérea principal permeable. Bronquiectasia quística aislada apicoposterior del LSI. Cisura accesoria medial del LID como variante. No se observa focos de condensación ni nódulos mayores de 4 mm. Bandas atelectásicas y tenue retículo subpleural posterior de aspecto hipoventilatorio. Atelectasia en banda lingular inferior. Superficies pleurales sin alteraciones. Corazón de tamaño normal. Gruesas calcificaciones en plano valvular aórtico, y otra pequeña en el mitral. Calcificaciones coronarias. Pericardio fino. Grandes vasos mediastínicos elongados y de calibre normal. Calcificaciones parietales aórticas y en vasos supraaórticos. No se observa adenopatías mediastínicas. Esófago de calibre normal. Pequeña hernia hiatal. Extensos cambios degenerativos de la columna cervico-dorsal y lumbar visible, con fracturas por insuficiencia con aplastamiento variable de los cuerpos vertebrales T6, T7, T9, T11-L1 y L3.
Impresión diagnóstica: Bronquiectasia quística aislada apicoposterior izquierda. Degeneración esclerótica valvular aórtica. Ateromatosis aortocoronaria y supraaórtica. Pequeña hernia hiatal. Fracturas por insuficiencia de cuerpos vertebrales tóraco-lumbares.